TOMOGRAFÍA COMPUTADA DE TÓRAX

DESCRIPCIÓN DE HALLAZGOS:
Tráquea y bronquios principales permeables y de calibre normal. Enfisema pulmonar bilateral asociado a bulas, de hasta 4.6 cm de diámetro. En el parénquima pulmonar persiste el compromiso intersticial visible en estudio previo, sin cambios significativos y caracterizado por aumento de densidad en vidrio esmerilado, opacidades lineales y bronquiectasias por tracción. No se observan nódulos pulmonares. Superficies pleurales normales. En el mediastno se visualizan numerosos linfonodos todos ellos menores de 10 mm. Corazón de tamaño normal. Grandes vasos de configuración y calibre conservado. Dilatación del esófago torácico con contenido aéreo en su interior.

IMPRESIÓN DIAGNÓSTICA:
Enfisema pulmonar. Enfermedad pulmonar intersticial fibrosa asociada a colagenopatía. Dilatación esofágica.